TC de tórax

Descripción de hallazgos:
Árbol tráqueo-bronquial principal permeable con algunas calcificaciones parietales. Grandes vasos mediastínicos de trayecto y calibre normal. Elongación de troncos arteriales supra-aórticos. Ateromatosis calcificada de aorta. No se observan masas en el mediastino. Corazón levemente aumentado de tamaño. Bronquiectasias de bronquios segmentarios lingulares, probablemente de origen cicatricial. Pulmones sin imágenes de condensación. Algunas bandas lineales atelectásicas basales derechas. Nódulo de 5 mm en segmento basal lateral del lóbulo inferior izquierdo, de aspecto indeterminado. Pequeñas imágenes quísticas aisladas. No se observa derrame pleural. No se observa linfonodos mediastínicos aumentados de tamaño. Algunos Linfonodos calcificados.

Impresión diagnóstica:
Examen sin hallazgos de masa mediastínica. Pequeño nódulo pulmonar izquierdo de naturaleza indeterminada. Bronquiectasias en segmento lingular.